TC de tórax
Hallazgos: Árbol traqueo-bronquial principal permeable. Pulmones adecuadamente insuflados, sin imágenes de condensación. Nódulo sólido, rodeado de un halo de vidrio esmerilado en la región apical del pulmón derecho, mide 11 mm. (Imagen 59). Superficies pleurales y pericardio sin alteraciones. Corazón de tamaño normal. Grandes vasos mediastínicos de trayecto y calibre normales. Placas de ateroma calcificado marginales del arco aórtico y aorta descendente. No se observan linfonodos mediastínicos aumentados de tamaño. Cambios degenerativos de columna dorsal, no se observan lesiones traumáticas ni infiltrativas evidentes. Cateter de quimioterapia, con reservorio ubicado en el plano subcutáneo de la región pectoral izquierda y extremo distal en aurícula derecha. Incidentalmente se observa un aumento de tamaño del lóbulo tiroideo izquierdo, con su porción inferior en el mediastino superior. Ha disminuido de tamaño adenopatía paracardíaca y retrocrural, en especial la primera.. La lesión paracardíaca actualmente mide 10 mm y está parcialmente definida.
Impresión: Aparición de un nódulo pulmonar apical derecho, que puede ser de origen inflamatorio. Se sugiere control. Disminución significativa de tamaño de adenopatía paracardíaca y retrocrurales. Bocio intratorácico.